Informe de TC de tórax

Hallazgos:
Los múltiples nódulos pulmonares visualizados en exámenes anteriores no presentan cambios de morfología ni tamaño. El nódulo pulmonar que era visible en el lóbulo superior izquierdo y otro en el lóbulo inferior izquierdo que habian aparecido en el examen anterior actualmente no se observan. No han aparecido otros nódulos pulmonares. Superficies pleurales normales. Grandes vasos de configuración y calibre conservado. Corazón de tamaño normal. No se observa linfonodos hiliares o mediastínicos aumentados de tamaño.

Impresión:
Control nódulos pulmonares sin cambios significativos al comparar con exámenes anteriores.